Hallazgos: Vía aérea principal permeable. Tubo traqueal a 58 mm de la carina. Atelectasia parcial de los lóbulos inferiores, mayor a izquierda. No se observa nódulos de carácter sospechoso. Pequeña opacidad en vidrio esmerilado periférica del segmento posterior del lóbulo superior derecho, inespecífica. Leve derrame pleural bilateral, algo mayor a izquierda. Tiroides aumentada de tamaño, con nódulos bilaterales, el mayor de realce heterogéneo en el lóbulo derecho de 25 mm. Grandes vasos mediastínicos permeables. Leve dilatación del tronco arteria pulmonar, mide 30 mm. También hay leve dilatación de la aorta ascendente, mide 40 mm. Placas de ateroma calcificadas parietales aórticas y en el origen de los troncos supraaórticos. Corazón de tamaño conservado. No se observa derrame pericárdico. Sonda enteral avanzada a abdomen. No se observan adenopatías. Catéteres centrales derechos, con extremos en vena cava superior. Secuelas de fracturas costales anteriores izquierdas.
Impresión diagnóstica: Leve derrame pleural bilateral. Atelectasias bibasales. Leve dilatación de la aorta ascendente y del tronco arterial pulmonar. Ateromatosis aórtica. Bocio nodular.